INFORME DE TC DE TÓRAX
HALLAZGOS: Tráquea y bronquios permeables. Banda atelectásicas basales bilaterales y leve vidrio esmerilado, mayor a derecha. No se observan focos de condensación. Pequeño nódulo de 5 mm en el lóbulo superior derecho (imagen 65). Superficies pleurales normales, sin derrame. Aorta torácica y arteria pulmonar de calibre conservado. Placas de ateroma en la pared aórtica. Corazón de tamaño normal. Ganglios mediastínicos aumentados de tamaño de hasta 15 mm. Tiroidectomía izquierda. No se observan adenopatías cervicales inferiores y/o axilares. Estructura ósea sin lesiones.
IMPRESIÓN: Banda atelectásicas bilaterales, mayor derecha. Adenopatías mediastínicas, posiblemente reactivas. Pequeño nódulo pulmonar derecho inespecífico.